Descripción de hallazgos: Adecuado contraste de arteria pulmonar y ramas principales. En arteria para el segmento anterior del lóbulo superior izquierdo se observa un defecto de llene marginal compatible con un trombo. El tronco de la arteria pulmonar mide 20 mm. Corazón de tamaño normal, con una relación ventrículo derecho- ventrículo izquierdo menor a 1. Aorta torácica de calibre normal, con placas de ateroma especialmente a nivel del cayado. Linfonodos hiliares levemente aumentados de tamaño. No se observan focos de condensación. Tenues opacidades en vidrio esmerilado, con áreas de atenuación en mosaico. Fenómenos atelectásicos bibasales. No se observa derrame pleural ni neumotórax. Hernias diafragmáticas posterior derecha y posteromedial izquierda con contenido adiposo. Pequeñas imágenes hipodensas renales bilaterales, la mayor de ellas de 20 mm a derecha, de aspecto quístico. Medio de contraste en sistema excretor bilateral, probablemente de examen previo (coronariografía).
Impresión: Compatible con tromboembolismo pulmonar segmentario. Ateromatosis cálcica aórtica.